TC DE TÓRAX

DESCRIPCIÓN DE HALLAZGOS:
Árbol traqueobronquial principal permeable. Múltiples sólidos bilaterales, de bordes espiculados y con broncograma aéreo, destacando una masa de 40 x 23 x 54 mm en sus diámetros anteroposterior, transverso y longitudinal respectivamente, ubicada en el segmento superior del lóbulo inferior izquierdo. Destaca un nódulo cavitado de 24 mm en el segmento apicoposterior del lóbulo superior izquierdo. Engrosamiento septal y retículo intralobulillar asociado a algunas bronquielectasias por tracción de predominio basal y periférico. No se observan zonas de panal. Superficies pleurales y pericardio sin alteraciones. Principales vasos mediastínicos de calibre y trayecto normales, permeables. Linfonodo mediastínico paratraqueal inferior derecho aumentado de tamaño hasta 11 mm. Linfonodo paraesofágico de 9 mm. Incidentalmente se observa hígado de bordes nodulares, con hipertrofia relativa del caudado. Bazo aumentado de tamaño hasta 14 cms, quistes renales derechos, el mayor de 32 mm. No se observan lesiones óseas traumáticas ni destructivas en el esqueleto toráxico.

IMPRESIÓN:
Múltiples nódulos sólidos bilaterales de aspecto neoplásico, destacando nódulo cavitado en lóbulo inferior izquierdo. Como diagnóstico diferencial considerar vasculitis. Hallazgos sugerentes de enfermedad intersticial pulmonar difusa con elementos de fibrosis, patrón posible UIP. Adenopatías mediastínicas.